Hallazgos: Árbol traqueo-bronquial principal permeable, con tubo traqueal a 32 mm de la carina. Atelectasias segmentarías y bandas atelectásicas bilaterales. No se observan imágenes de condensación ni nódulos sospechosos. Leve derrame pleural derecho y laminar izquierda. Corazón de tamaño normal. Pericardio sin alteraciones Grandes vasos mediastínicos de trayecto y calibre normales. Catéter venoso central derecho, con extremo distal en vena cava superior No se observan linfonodos mediastínicos aumentados de tamaño. Cambio degenerativo de la columna dorsal. Secuelas de fractura de apófisis espinosa de C6 y C7. Tiroides aumentada de tamaño con nódulo hipodenso en el lóbulo tiroideo derecho.
Impresión: Atelectasias segmentarías y subsegmentarias bilaterales. Derrame pleural bilateral leve. Nódulo tiroideo derecho, se sugiere estudio dirigido.